Tomografía computada de tórax
Hallazgos: Árbol traqueo-bronquial principal permeable. Ha aparecido engrosamiento septales interlobulillar en ambos lóbulos inferiores, con opacidades en vidrio esmerilado de distribución peribroncovascular. Imágenes similares en menor cuantia en lóbulo medio y língula. No se observa imágenes de condensación ni han aparecido nódulos pulmonares No se observa derrame pleural ni pericárdico. Corazón de tamaño normal. Grandes vasos mediastínicos de trayecto y calibre conservados. No se observan linfonodos mediastínicos mayores de 10 mm. Esqueleto torácico sin evidencias lesiones traumáticas ni infiltrativas. Pequeña hernia hiatal por deslizamiento. Reservorio subcutáneo pectoral derecho con catéter con extremo distal en vena cava superior.
Impresión: Examen sin evidencias de diseminación torácica secundaria. Compromiso pulmonar bilateral de reciente aparición, posiblemente manifestación de toxicicad a drogas.